Descripción de hallazgos:
Vía aérea principal permeable. No se observa focos de condensación. Persiste sin cambios nódulo subpleural de 4 mm en el segmento superior del lóbulo inferior izquierdo (imagen 126). No se observa otros nódulos. No se observa derrame pleural. Grandes vasos mediastínicos permeables y de calibre conservado. Corazón de tamaño normal. No se observa pericárdico. No se observa adenopatías. Esqueleto torácico sin lesiones destructivas.

Impresión diagnóstica:
Pequeño nódulo pulmonar del lóbulo inferior izquierdo, estable.